TC de tórax
Descripción de hallazgos: Neumotórax izquierdo de moderada cuantía. Pequeños quistes subpleurales en el vértice del pulmón derecho. A ese nivel se observa un discreto aumento de grosor de la pleura visceral. También se observan pequeños quistes subpleurales en el vértice del pulmón izquierdo. El árbol traqueo bronquial principal se observa permeable. Las estructuras vasculares mediastínicas no presentan alteraciones. No se observan linfonodos mediastínicos aumentados de tamaño. Cámaras cardíacas de tamaño normal.